Informe de TC de tórax
Hallazgos: Examen limitado por artefacto de movimiento. Moderada cantidad de contenido correspondiente a secreciones adosado a la pared en bronquio fuente derecho y ocupando el lumen en bronquios lobares del LID y LM. Condensación y atelectasia del segmento superior y basal posterior del lóbulo inferior derecho y basal posterior del LII. Superficies pleurales y pericardio sin alteraciones evidentes. Corazón de tamaño normal. Porciones visibles de grandes vasos mediastínicos de trayecto y calibre normales. No se observan linfonodos mediastínicos aumentados de tamaño. En la unión del tercio medio y proximal de la diáfisis clavicular izquierda se identifica una fractura de rasgo transverso, con moderada conminución y cabalgamiento anterior de aproximadamente 12mm del fragmento distal, asociado a aumento de densidad espontáneo de las partes blandas adyacentes , compatible con hematoma. No se observa neumotórax. Sonda enteral por esófago toráxico con extremo dirigido al abdomen.
Impresión: Condensación atelectásica bibasal, mayor a derecha asociada a impactación mucosa bronquial lobar del LID y LM. Fractura cabalgada de clavícula izquierda.